Informe de TC de tórax

Hallazgos:
Tráquea y bronquios principales permeables. Finas opacidades lineales y reticulares, inespecíficas en lóbulo medio y língula. No observo áreas de condensación. Nódulo en vidrio esmerilado de 5 mm en lóbulo inferior izquierdo (imagen 234). Nódulo mixto de 5 mm con área sólida de 3 mm en lóbulo inferior derecho (imagen 178). No observo alteración de la pleura, ni el pericardio. Corazón y grandes vasos mediastino de calibre y trayecto normales. No hay adenopatías hiliares ni mediastínicas. Hernia hiatal por deslizamiento que contiene parte del fundus gástrico. No hay alteración de la pleura, ni el pericardio. Estructura ósea torácica sin lesiones destructivas.

Impresión:
Finas opacidades lineales y reticulares en lóbulo medio y língula, sin caracteres de especificidad. Nódulos pulmonares sub sólidos, de naturaleza indeterminada, se sugiere controlar.